Hallazgos: Tráquea permeable. Leve dilatación bronquial cilíndrica los lóbulos inferiores. Condensación masiforme central en el segmento anterior del lóbulo superior derecho, que se extiende al hilio pulmonar hasta alcanzar el nivel infracarinal, determina amputación de las estructuras broncovasculares para dicho segmento, contacta y comprime la vena cava superior, que se encuentra permeable y engloba la vena pulmonar superior derecha, que también está permeable. Nódulos pulmonares sólidos de distribución aleatoria bilaterales (al menos 10), el mayor en el segmento medial del lóbulo medio de 17 mm. Leve enfisema pulmonar paraseptal sustancial. Algunas opacidades reticulares y en vidrio esmerilado subpleurales de predominio basal, con escasas bronquiolectasias por tracción. No se observa derrame pleural. Aorta y arteria pulmonar permeables y de calibre conservado. Placas de ateroma parcialmente calcificadas parietales aórticas. Corazón de tamaño normal. Calcificaciones coronarias. No se observa derrame pericárdico. Pequeña hernia hiatal por deslizamiento. Adenopatías paratraqueal inferior derecha y subcarinal de hasta 14 mm. Linfonodos cervical inferior derecho de 14 mm e hiliar izquierdo de 8 mm, inespecíficos. Lesión de partes blandas asociada a osteólisis del sexto arco costal anterior izquierdo y lesiones osteolíticas escapular derecha y otra más pequeña en la espina de la escápula izquierda. Secuelas de fracturas costales derechas.
Impresión diagnóstica: Condensación de aspecto neoplásico del lóbulo superior derecho con extensión hiliar. Nódulos pulmonares bilaterales, adenopatías mediastínicas y lesiones osteolíticas costal izquierda y escapulares compatibles con implantes secundarios. Ateromatosis aortocoronaria Enfisema pulmonar. Signos de enfermedad pulmonar difusa con algunos elementos de fibrosis, con patrón de posible UIP. Hernia hiatal.